TC DE TÓRAX
HALLAZGOS: Opacidades reticulares intralobulillares y en “vidrio esmerilado” en ambos pulmones, distribuidas preferentemente en los lóbulos inferiores y en el segmento lateral del lóbulo medio. Se asocian a bronquiolectasias por tracción lo que indica fibrosis. No se observa panal. No se observa foco de condensación. Arbol tráqueo bronquial principal permeable. Abundantes placas calcificadas en las paredes aórticas. Calcificaciones en arterias coronarias y plano valvular aórtico. Cámaras cardíacas de tamaño dentro de rangos normales. No se observa derrame pericárdico. En el espacio mediastínico pre-vascular se observa un nódulo de 2 cm de diámetro, con densidad en el rango líquido.
IMPRESIÓN: El compromiso pulmonar descrito es compatible con manifestación pulmonar de su enfermedad de base, pudiendo corresponder a NSIP fibrosa o UIP. Nodulo mediastínico anterior, posiblemente quístico. Considerando su patología de base, considerar entre los diagnósticos diferenciales degeneración quistica de un timoma